Tomografía computada de tórax
Hallazgos: Aorta torácica ascendente con mínima calcificación parietal y levemente dilatada, alcanza 44 mm en su porción distal. El arco aórtico con leve calcificación mide aproximadamente 31 mm. Aorta torácica descendente con leve calcificación parietal de calibre normal, mide 24 mm. Configuración habitual de los troncos supraaórticos, identificando escasas calcificaciones en subclavias. Corazón de tamaño normal, con calcificaciones en el plano del anillo mitral. Calcificaciones coronarias. Pericardio fino, sin derrame ni adherencias fijas a la pared anterior del tórax. Tronco de la arteria pulmonar de calibre normal. Vía aérea central principal permeable. Pulmones sin focos de condensación ni nódulos sospechosos. No identifico adenopatías mediastínicas. Esqueleto torácico sin lesiones agresivas.
Impresión: Leve dilatación de la aorta ascendente, con mínima calcificación parietal. Enfermedad ateromatosa vasos coronarios.